TC de tórax
Descripción de hallazgos: Examen técnicamente adecuado, con buena opacificación de la arteria pulmonar y sus ramas. No se observan defectos de llene en el árbol arterial pulmonar compatibles con trombos. Tronco de la arteria pulmonar de 22 mm de diámetro. Cámaras cardiacas de tamaño conservado, con relación VD/VI < 1. Calcificación del anillo mitral y de las arterias coronarias. Grandes vasos mediastínicos de calibre conservado, con calcificaciones parietales en aorta y los vasos supraaórticos. No se observan linfonodos mediastínicos aumentados de tamaño. Líquido laminar pleural derecho, sin cambios. Calcificaciones pleurales bilaterales. Pericardio sin alteraciones. Tráquea y bronquios principales permeables. Ocupación con contenido hipodenso de bronquios segmentarios y subsegmentarios de la língula, basales del lóbulo inferior derecho y principalmente del lóbulo inferior izquierdo, sin cambios. Los focos de condensación mal definidos, con densidad heterogénea de los segmentos basales posteriores lateral de los lóbulos inferiores, conocidos, no presentan cambios significativos. Leve enfisema pulmonar paraseptal y centrolobulillar. El resto del estudio no muestra medio de relevancia consignar.
Impresión: Examen sin evidencias de tromboembolismo pulmonar. Neumonía multifocal, sugerente de neumonía aspirativa, sin cambios.